Tomografía computada de tórax

Descripción de hallazgos:
Examen técnicamente adecuado, con buena opacificación de la arteria pulmonar y sus ramas, sin embargo con artefactos por movimientos. No se observan defectos de llene en el árbol arterial pulmonar compatibles con trombos. Tronco de la arteria pulmonar de 27 mm de diámetro. Cámaras cardiacas de tamaño conservado, con relación VD/VI < 1. Gruesas calcificaciones en arco aortico, sus principales troncos supraaorticos y aorta descendente. Se observan algunos linfonodos pretraqueales de hasta 10 mm. Superficies pleurales y pericardio sin alteraciones. Árbol traqueo-bronquial principal permeable. Condensaciones atelectásicas en ambos segmentos posteriores de lóbulos inferiores. Opacidades en vidrio esmerilado bilaterales que pueden estar en contexto de hipoinsuflación. Moderado derrame pleural bilateral. Esqueleto torácico sin lesiones traumáticas ni infiltrativas evidentes.

Impresión:
Examen sin evidencias de tromboembolismo pulmonar. Moderado derrame pleural bilateral. Condensaciones atelectásicas de segmentos posteriores de ambos lóbulos inferiores. Ateromatosis cálcica de la aorta torácica y sus principales ramas.